TC de tórax

Hallazgos:
Pulmones hipoinsuflados. Tráquea y bronquios permeables. En el parénquima pulmonar se observa aumento de densidad en vidrio esmerilado en el segmento ápico-posterior del lóbulo superior izquierdo y escaso en língula y segmento superior del lóbulo inferior de este mismo lado, hallazgo inespecífico que puede corresponder a un compromiso infeccioso. Moderado derrame pleural bilateral. Grandes vasos de calibre y configuración normal. Ateromatosis aórtica. Corazón de tamaño normal. No se observa derrame pericárdico. En la región supraclavicular izquierda se observa una masa de 5 x 2,5 cm con densidad de partes blandas, de límites parcialmente definibles en este examen sin uso de contraste y sin calcificaciones que puede corresponder a un conglomerado de adenopatías a este nivel. Espondilosis dorsal. Ascitis.

Impresión:
Moderado derrame pleural bilateral. Opacidades en vidrio esmerilado en el lóbulo superior izquierdo que pudieran corresponder a un compromiso infeccioso. Masa supraclavicular izquierda sugerente de un conglomerado de adenopatías.